Tomografía computada de tórax
Hallazgos: Examen técnicamente adecuado, con buena opacificación de la arteria pulmonar y sus ramas. No se observa defectos de llene centrales compatibles con trombos. Tronco de la arteria pulmonar de calibre aumentado, mide 33 mm. Corazón aumentado de tamaño, a expensas de cavidades derechas, con relación VD /VI, mayor a 1. Resto de grandes vasos mediastínicos de trayecto y calibre normales. Ateromatosis cálcica de la raíz aórtica, arco aórtico y aorta descendente. Catéter venoso yugular derecho con extremo distal en vena cava superior. Linfonodos mediastínicos paratraqueales inferiores de hasta 10 mm. Leve derrame pleural bilateral. Árbol traqueo bronquial- principal permeable. Tubo traqueal con extremo distal a 35 mm de la carina. Opacidades nodulares centrolobulillares en el lóbulo superior derecho, asociado a pequeño foco de relleno alveolar. Atelectasias bibasales. Esqueleto torácico sin lesiones traumáticas ni destructivas. Sonda enteral avanzada a abdomen. Signos de daño hepático crónico. Moderada cantidad de líquido libre peritoneal perihepático y periesplénico.
Impresión diagnóstica: Examen sin evidencia de tromboembolismo pulmonar. Pequeño foco de relleno alveolar y signos de bronquiolitis en el lóbulo superior derecho. Signos de hipertensión pulmonar. Derrame pleural bilateral. Ascitis moderada. Ateromatosis cálcica de la aorta.